Descripción de hallazgos: Vía aérea principal permeable. No se observa imágenes de condensación. En particular, no se observa signos sugerentes de enfermedad pulmonar difusa. Nódulo pulmonar de 5 mm subpleural en el segmento apical del lóbulo superior derecho. No se observa derrame pleural. Grandes vasos mediastínicos de calibre conservado. Corazón de tamaño normal. Linfonodos mediastínicos de tamaño normal.
Impresión diagnóstica: Nódulo pulmonar de naturaleza indeterminada.